Informe de TC de tórax

Hallazgos:
Árbol tráqueo-bronquial principal permeable. Grandes vasos mediastínicos de trayecto y calibre normal. Pulmones bien insuflados, sin sombras de condensación. Banda atelectásica subsegmentaria en el lobulo medio. Dos nódulos de 3mm en el segmento apicoposterior del LSI. En analisis retrospectivo, estos ya estaban presentes en examenes previos, aparentemente sin cambios (distinto espesor de corte ). No se observa derrame pleural. No se observa linfonodos mediastínicos aumentados de tamaño. Corazón de tamaño normal.

Impresión diagnóstica:
Nódulos pulmonares de aspecto indeterminado. Banda atelectásica subsegmentaria en el lobulo medio.